Hallazgos:
El pequeño nódulo de 2 mm. del lóbulo superior izquierdo no presenta cambios. No han aparecido otros nódulos. No se observan focos de condensación ni signos de enfermedad intersticial. Grandes vasos de configuración y calibre normal. Ateromatosis aórtica. No se observan linfonodos mediastínicos o hiliares aumentados de tamaño. Superficies pleurales normales. Catéter de quimioterapia con extremo en vena cava superior.

Impresión:
Examen sin cambios al comparar con estudio previo.